Informe de TC de tórax
Descripción de hallazgos: Vía aérea principal permeable. No se observa focos de condensación. No se observa nódulos pulmonares mayores de 4 mm. Discreto engrosamiento septal periférico en el LID. Leve derrame pleural derecho. Aumento de tamaño de la aurícula izquierda. No se observa derrame pericárdico. Destaca la presencia de una masa de partes blandas mal delimitada en la región mamaria derecha, que compromete gran parte el cuadrante superior derecho del tórax, se extiende a la pared torácica comprometiendo el plano muscular y determinando significativa disminución de calibre de la arteria subclavia derecha, que se encuentra permeable. No hay representación de la vena subclavia derecha en este estudio. Dicha masa se asocia la presencia de adenopatías supraclaviculares, cervicales inferiores, retropectorales y axilares derechas de hasta 16 mm y a signos de osteopenia de los arcos costales anteriores 1º y 2º derechos, este último, con una lesión osteolítica con reacción perióstica de tipo agresivo. También se identifica linfonodos en la cadena mamaria interna derecha aumentados de tamaño hasta 9 mm y en la región axilar izquierda de 16 mm. Escasas calcificaciones parietales aórticas en troncos supraaórticos. Linfonodo retrocrural derecho de 6 mm. Signos de daño de tipo crónico asociado a hipertensión portal.
Impresión diagnóstica: Extensa masa mamaria y pectoral derecha de aspecto neoplásico con compromiso de pared torácica y de vasos axilares según lo descrito, asociada a adenopatías cervicales inferiores, axilares, retropectorales y mamarias internas ipsilaterales. Adenopatía axilar izquierda. Leve derrame pleural derecho. Engrosamiento septal periférico en el lóbulo inferior derecho, inespecífico, pudiera corresponder linfangitis carcinomatosa inicial.